Informe de TC de tórax

Descripción de hallazgos:
Tráquea y bronquios principales permeables y de calibre normal. Bronquiolectasias en el lóbulo inferior derecho. Pequeños nódulos pulmonares derechos de hasta 3 mm, completamente calcificados, de aspecto benigno. Enfisema centrolobulillar y paraseptal, predominante en ambos lóbulos superiores. Condensación atelectásica de los segmentos basales del lóbulo inferior izquierdo, con ocupación del lumen de las estructuras bronquiales por secreciones. Opacidades reticulares con áreas de atenuación en vidrio esmerilado distribuidas en los segmentos posteriores de ambos campos pulmonares, asociadas a engrosamiento septal interlobulillar en ambos lóbulos inferiores. Extensa ateromatosis mixta de la aorta y ramas principales, de forma y distribución irregulares, con algunas exofíticas, alcanzando a nivel del cayado un diámetro de aprox. 8 mm. Corazón aumentado de tamaño. Ateromatosis de arterias coronarias. No se observan linfonodos mediastínicos aumentados de tamaño. Leve derrame pleural bilateral. Aumento de tamaño del lóbulo tiroideo derecho, com una imagen hipodensa de 5 mm, que, de estimarse necesario, se sugiere caracterizar com ecotomografía. Imágenes hipodensas en ambos riñones, de hasta 21 mm de aspecto quístico. Lesiones focales hipodensas hepáticas de hasta 8 mm, de aspecto quístico.

Impresión:
Los hallazgos descritos son compatibles con congestión pulmonar cardiogénica. Condensación del lóbulo inferior izquierdo. Derrame pleural bilateral. Enfisema pulmonar. Ateromatosis aórtica severa y de arterias coronarias.